Tomografía computada de tórax
Descripción de hallazgos: Tráquea y bronquios principales permeables. Enfisema centrolobulillar predominantemente en lóbulos superiores. Densidad reticular intralobulillar subpleural, asociado a leve engrosamiento septal, predominantemente en lóbulos inferiores. Área de aproximadamente 2,5 cm en segmento superior de la língula con micronódulos en forma de árbol en brote, presente en examen previo. No se observan focos de condensación. Vasos mediastínicos de calibre conservado. La arteria pulmonar mide 29 mm, la aorta ascendente 30 mm y la descendente 24 mm. Calcificaciones parietales aórticas. No se observan linfonodos mediastínicos, hiliares ni parietales aumentados de tamaño. Pleura y pericardio sin alteraciones. Corazón de tamaño normal. Estructura ósea sin alteraciones significativas.
Impresión diagnóstica: Examen sin evidencia de diseminación torácica de patología de base. Enfisema pulmonar. Signos de enfermedad pulmonar intersticial más probablemente asociada al tabaco.